DESCRIPCIÓN DE HALLAZGOS: Árbol traqueo-bronquial principal permeable. Pulmones sin imágenes de condensación ni nódulos. Atelectasia lineal en segmento basal posterior del lóbulo inferior derecho. Superficies pleurales y pericardio sin alteraciones. Corazón de tamaño normal. Grandes vasos mediastínicos de trayecto conservado. Leve dilatación de tronco arteria pulmonar mide hasta 31 mm. Se observan algunas calcificaciones parietales del arco aórtico. No se observan adenopatías mediastínicas. Dilatación esofágica con contenido líquido, asociado a ascenso de la unión esofagogástrica. Tiroides aumentada de tamaño, con nódulos bilaterales. Múltiples lesiones osteolíticas redondeadas en la columna torácica, esternón, costillas y escápulas. Fractura del cuerpo vertebral T1, con leve pérdida de la alineación normal del muro posterior vertebral y pequeño fragmento óseo anterior desplazado.
IMPRESIÓN: Múltiples lesiones osteolíticas en el esqueleto torácico, concordante con diagnóstico de referencia, con fractura del cuerpo vertebral T1. Hernia gastro-esofágica tipo I. Bocio nodular. Leve ateromatosis aórtica. Leve dilatación del tronco de la arteria pulmonar.